Tomografía computada de tórax

Antecedentes:
Neoplasia de ovario en quimioterapia. Neutropenia severa. Sepsis de foco abdominal.

Descripción de hallazgos:
Artefactos de movimiento que limitan parcialmente la evaluación. Vía aérea permeable. Leve derrame pleural bilateral sin signos de tabicación con atelectasia pasiva pulmonar adyacente. No se observan focos de condensación o nódulos sospechosos. Aorta de trayecto y calibre conservado. Arteria pulmonar de calibre normal. Corazón normal. Vía venosa en la aurícula derecha. Linfonodos mediastínicos e hiliares de tamaño normal. Esófago distendido, con líquido en su interior. Estructura ósea sin lesiones destructivas. Cambios degenerativos de columna y articulaciones glenohumerales.

Impresión:
Sin hallazgos de sospechosos de un compromiso infeccioso pulmonar. Leve derrame pleural bilateral.